Hallazgos: Traquea y bronquios principales permeables. No se observa imágenes de condensación. Fenómenos atelectásicos en los lóbulos inferiores. Leve derrame pleural derecho. No se observa neumotórax. Gran masa sólida infiltrativa y mal delimitada que compromete la región cervical inferior, supero clavicular y la pared torácica anterolateral derecha, además del mediastino anterosuperior. Además se observa otra masa de menor tamaño de similares características en la región supraclavicular izquierda, axilar izquierda, retroperitoneo y mediastino medio y posterior. Dichas masas envuelven las estructuras vasculares. No hay representación de la vena yugular y braquicefalica derechas. Venas cava superior e inferior permeables y de calibre conservado. Aumento de calibre de la vena ácigos, la cual se ve envuelta con masa periaortica y no se representa en su tercio distal, posiblemente ocuida. Circulación colateral y acentuado edema en la pared torácica derecha. Aorta torácica permeable y de calibre conservado. Corazón de tamaño normal. No se observa derrame pericárdico.
Impresión: Extensas masas correspondientes a conglomerados de adenopatías supraclavicular bilateral, axilar bilateral (mayor a derecha), mediastinicas y retroperitoneales compatibles con síndrome linfoproliferativo. Oclusion de venas yugular y subclavia derechas, y de la vena acigos, con edema del hemitorax derecho. Derrame pleural derecho.